Tomografía computada de tórax

Hallazgos:
Traquea y bronquios permeables, de calibre normal. No se observan focos de condensación. En el lóbulo medio persiste un nódulo de 7 mm sin variaciones. Superficies pleurales normales, sin derrame. Aorta torácica y arteria pulmonar de calibre conservado. Corazón de tamaño normal. No se observan adenopatías hiliares o mediastínicas. No se identifican lesiones óseas. Nódulo dermo-epidérmico dorsal sin cambios.

Impresión diagnóstica:
Pequeño nódulo pulmonar sin variaciones.